Descripción de hallazgos: Arbol tráqueo bronquial principal permeable. Estructuras vasculares mediastínicas sin alteraciones salvo algunas placas calcificadas en las paredes aórticas. No se observa linfonodos mediastínicos aumentados de tamaño. No se identifica nódulos pulmonares. Han aparecido nuevas lesiones osteoblásticas la 3° y 11° vértebras dorsales ( y ha aumentado de tamaño una ubicada en la 10° vértebra dorsal . Las restantes lesiones esqueleticas no presentan variaciones. IR: Co
Impresión: Saluda